TC de tórax
Hallazgos: Tráquea y bronquios principales permeables. Bronquiectasias cilíndricas en el lóbulo medio y lóbulos inferiores, sin cambios. La opacidad focal en vidrio esmerilado del segmento apicoposterior de lóbulo superior izquierdo no presenta cambios significativos en tamaño ni densidad. Mide aproximadamente 12 mm en el eje mayor. Dilatación de la aorta ascendente sin cambios significativos (42 mm). Calcificaciones parietales aórticas y en troncos supraaórticos. Corazón de tamaño conservado. Calcificaciones coronarias. No se observa adenopatías mediastínicas. Nódulo hipodenso hepático de aspecto quístico de 14 mm.
Impresión diagnóstica: Opacidad focal en vidrio esmerilado en el lóbulo superior izquierdo, estable en tamaño y densidad. Bronquiectasias bilaterales. Dilatación de aorta ascendente. Ateromatosis aortocoronaria.